DESCRIPCIÓN DE HALLAZGOS: Examen técnicamente adecuado, con buena opacificación de la arteria pulmonar y sus ramas. No se observan defectos de llene en el árbol arterial pulmonar compatibles con trombos. Tronco de la arteria pulmonar de 29 mm de diámetro. Corazón aumentado de tamaña a expensas del ventrículo izquierdo, el que se observa dilatado, manteniendo la relación VD/VI < 1. Restantes grandes vasos mediastínicos sin alteraciones. Ateromatosis aorto-coronaria. Stent en tronco izquierdo y circunfleja. No se observan linfonodos mediastínicos aumentados de tamaño. Moderado derrame pleural bilateral. Árbol traqueo-bronquial principal permeable. Pulmones marcadamente hipoinsuflados, sin imágenes de condensación. Patrón de atenuación en mosaico que puede estar dado por la espiración. Quistes enfisematosos bilaterales. Atelectasias pasivas bibasales. Esqueleto torácico sin lesiones traumáticas ni infiltrativas evidentes.
IMPRESIÓN: Examen sin evidencias de tromboembolismo pulmonar. Derrame pleural bilateral moderado. Cardiomegalia, con dilatación del ventrículo izquierdo. Ateromatosis aorto coronaria.